Tomografía computada de tórax

Descripción de hallazgos:
Tráquea y bronquios principales permeables. Extensas áreas de opacidad en vidrio esmerilado en todos los lóbulos pulmonares, de predominio periféricas, algunas de ellas redondeadas y con áreas de relleno alveolar. No se observa derrame pleural. Corazón aumentado de tamaño expensa de cavidades izquierdas. Superficie pericárdica sin alteraciones. Tronco de la arteria pulmonar dilatado, mide hasta 42 mm. El resto de los grandes vasos mediastínicos de calibre conservados. Adenopatías paraaórticas de hasta 12 mm, hiliar izquierda de 9 mm y paratraqueal inferior derecha de 10 mm. En el esqueleto torácico no se observan lesiones óseas destructivas. Cambios degenerativos dorsolumbares. Densidad hepática disminuida en forma difusa. En el lóbulo hepático derecho se observa una lesión hipodensa de 18 mm. Vesícula poco distendida, con al menos dos cálculos de 12 y 22 mm.

Impresión:
Extensas opacidades en vidrio esmerilado bilaterales, con algunas áreas de relleno alveolar, sugerente de patrón típico de neumonía COVID 19. Cardiomegalia. Hipertensión pulmonar. Adenopatías mediastínicas e hiliares. Esteatosis hepática. Colecistolitiasis.